Descripción de hallazgos:
Árbol traqueo-bronquial principal permeable. Impactaciones mucosas en LSI (imagen 116) y LSD (imagen 91, 95 y 114). No se observan imágenes de condensación. Pequeños nódulos pulmonares sólidos de 5 mm y 4 mm en el segmento basal lateral del LID (imagen 179) sin cambios desde junio de 2019. Nódulos de 3 mm en segmento anterior del LSD (imágenes 90 y 100) sin cambios desde 2010, benignos. Trazas de enfisema centrolobulillar de predominio en lóbulos superiores. Superficies pleurales y pericardio sin alteraciones. Corazón de tamaño normal. Grandes vasos mediastínicos de calibre y trayecto normal. No se observan linfonodos mediastínicos mayores de 10 mm. Pequeña hernia hiatal por deslizamiento. Esqueleto torácico sin lesiones de aspecto agresivo. Fusión de cuerpos vertebrales T1 y T2, sin cambios. Pequeñas litiasis caliciales derechas de hasta 4 mm en riñón derecho, si hidronefrosis.

Impresión:
Pequeños nódulos pulmonares derechos estables, de comportamiento benigno (Lung-RADS 2). Leve enfisema pulmonar. Pequeña hernia hiatal. Nefrolitiasis derecha no obstructiva.